TC de tórax
Descripción de hallazgos: Árbol tráqueo-bronquial principal permeable. Grandes vasos mediastínicos de trayecto y calibre normal. Ateromatosis cálcica de arco áortico y arterias coronarias. Pulmones bien insuflados, sin imágenes de condensación. Nódulo calcificado apical derecho de 3mm. Áreas de fibrosis adyacente a osteofitos vertebrales dorsales. No se observa derrame pleural. No se observa linfonodos mediastínicos aumentados de tamaño. Corazón de tamaño normal.
Impresión: Nódulo apical derecho de aspecto benigno. Ateromatosis cálcica de la aorta y arterias coronarias.